Hallazgos:
Examen limitado por artefacto de movimiento Árbol tráqueo-bronquial principal permeable. Pulmones hipoinsuflados, con imágenes de atelectasia pasiva de segmentos basales izquierdos. Derrame pleural bilateral, de leve cuantía a derecha y moderada a izquierda. No se observa neumotórax. Linfonodos mediastínicos aumentados de tamaño, de hasta 23 mm a nivel subcarinal. Cámaras cardiacas aumentadas de tamaño normal. No se observa derrame pericardico. Grandes vasos mediastínicos de trayecto y calibre normal, con placas de ateroma calcificadas.

Impresión:
Derrame pleural bilateral, de predominio izquierdo con atelectasias basales secundarias. Adenopatias mediastínicas.